Tomografía computada de tórax

Hallazgos:
Árbol traqueo-bronquial principal permeable. Pulmones adecuadamente insuflados, sin imágenes de condensación ni nódulos sospechosos. Han aparecido tenues opacidades en vidrio esmerilado peribronquiales en el segmento superior del lóbulo inferior derecho. Trazas de enfisema centrolobulillar. Nódulos poligonales pericisurales bilaterales, con aspecto de linfonodos intrapulmonares, sin cambios. Superficies pleurales y pericardio sin alteraciones. Corazón de tamaño normal. Grandes vasos mediastínicos de trayecto y calibre normales. Mínima ateromatosis mixta aórtica. No se observan linfonodos mediastínicos ni axilares aumentados de tamaño. Alteración difusa de la densidad en cuerpos vertebrales y costillas, sin cambios. Cambios degenerativos de la columna dorsal.

Impresión diagnóstica:
Examen sin evidencias de diseminación pulmonar. Han aparecido tenues opacidades peribronquiales en vidrio esmerilado en lóbulo inferior derecho, que pudieran ser de origen inflamatorio infeccioso. Considerar controlar. Imágenes vertebrales y costales, sin cambios. Resto del examen sin nuevos hallazgos.